HALLAZGOS:
Tráquea y vía aérea principal permeable. Moderado derrame pleural izquierdo. Atelectasias pasivas subsegmentarias de todos los segmentos del lóbulo inferior y lingular inferior. No se observa derrame pleural a derecha. No hay evidencia de engrosamiento pleural. Corazón aumentado de tamaño, a expensas de ventrículo y aurícula izquierdos. Grandes vasos mediastínicos de configuración habitual. Calibre del tronco de la arteria pulmonar de 27 mm, en el límite normal superior. Linfonodos mediastínicos de tamaño normal. Aorta torácica de calibre normal, con calcificaciones parietales.

IMPRESIÓN DIAGNÓSTICA:
Moderado derrame pleural izquierdo asociado a atelectasias pasivas del lóbulo inferior según lo descrito. Cardiomegalia.